Tomografía computada de tórax

Hallazgos:
Tráquea y bronquios principales permeables. Pulmones poco insuflados con bandas atelectásicas bilaterales de predominio basal. Pequeños nódulos pulmonares ovalados de menos de 4 mm subpleurales en lóbulos inferiores sugerentes de linfonodos. No observo focos de consolidación ni nódulos pulmonares sospechosos. Corazón y vasos del mediastino de calibre y trayecto normal, no observo adenopatías mediastínicas. Aumento de tamaño de la glándula tiroides. Se observa una pequeña hernia hiatal por deslizamiento.

Impresión:
Bocio. Atelectasias bibasales. Pequeños nódulos pulmonares concordantes con linfonodos intrapulmonares. Hernia hiatal.